TC de tórax
Hallazgos: Traquea y bronquios principales permeables. No se observan focos de condensación, nódulos pulmonares ni compromiso intersticial. En la región mediastínica anterior se ve una colección líquida aplanada homogénea, que corresponde a conglomerado de adenopatías necroticas del examen previo, tiene un espesor de 2,5 cm Adenopatías paratraqueales derechas, de hasta 11 mm, y supraclaviculares bilaterales, de hasta 25 mm, de menor tamaño que examen anterior. No se observan adenopatías subcarinales visualizadas en examen previo. Vasos mediastínicos permeables, de calibre conservado. Corazón de tamaño normal. No se observa derrame pleural ni pericárdico. Estructura óseas sin hallazgos significativos.
Impresión: Control de linfoma, con adenopatías mediastínicas y supraclaviculares de menor tamaño que estudio previo, en particular el conglomerado prevascular necrotico solo se ve representado por una coleccion liquida.